HALLAZGOS: Arbol tráqueo bronquial principal permeable. Los focos de condensación y en vidrio esmerilado periféricos de patrón perilobulillar de lóbulos inferiores y medio han aumentado en extensión, sin evidenciar regresión con respecto a examen previo. Opacidades en vidrio esmerilado parcheadas bilaterales de predominio en lóbulos superiores de mayor extensión y densidad. No se observa nódulos pulmonares mayores a 4 mm. No hay derrame pleural. Silueta cardiaca de tamaño normal. Aorta ascendente mide 39 mm., aorta descendente mide 22 mm. y tronco de arteria pulmonar 27 mm. Ateromatosis aórtica con algunas calcificaciones parietales marginales en cayado de la aorta. No se identifican linfonodos mediastínicos aumentados de tamaño. Esqueleto óseo sin lesiones destructivas.
IMPRESIÓN: Focos de condensación y vidrio esmerilado multifocal con evidencias de progresión al comparar con estudio previo. Ateromatosis aórtica.